Tomografía computada de tórax
Descripción de hallazgos: Examen técnicamente adecuado, con adecuada opacificación de la arteria pulmonar y sus ramas, sin identificarse defectos de llene compatibles con trombos. Menor calibre del árbol arterial del lóbulo superior izquierdo, sin cambios. El tronco de la arteria pulmonar mide 28 mm. Aorta torácica de calibre normal. Ateromatosis aórtica y de vasos supraaórticos. Corazón de tamaño normal, con relación VD/VI menor a 1. No se observa derrame pericárdico. Ateromatosis coronaria. Superficies pleurales sin alteraciones. No se observan adenopatías mediastínicas. Pequeñas adenopatías axilares redondeadas bilaterales de hasta 11 mm sin cambios. Vía aérea principal permeable. Bandas fibrocicatriciales parcialmente calcificadas asociado a bronquiectasias quísticas y cilíndricas, con marcada disminución de volumen del LSI, sin cambios. Bandas retráctiles finas y bronquiectasias cilíndricas de menor magnitud en los restantes lóbulos pulmonares. Patrón en mosaico, con áreas de menor atenuación predominantemente en hemicampo izquierdo donde las estructuras vasculares son de significativo menor calibre. Nódulos calcificados bilaterales, sin cambios. Enfisema paraseptal substancial y centroacinar confluente. Pequeños nódulos en vidrio esmerilado centrolobulillares bilaterales de predominio a derecha. Nódulo mamario izquierdo de 7 mm sin cambios. No se observan lesiones óseas de aspecto agresivo. Hígado con disminución difusa de su densidad. Lesiones focales de 16 mm y 50 mm en los segmentos II y VI, respectivamente, compatibles con hemangiomas, de similar tamaño. Nódulo peritoneal de 7 mm periesplénico sin cambios. Adenopatías en el hilio hepático de 11 mm y ligamento gastrohepático de hasta 8 mm, sin cambios. Colecistolitiasis.
Impresión diagnóstica: Sin evidencia de tromboembolismo pulmonar. Cambios fibrocicatriciales y bronquiectasias bilaterales, de mayor magnitud en LSI. Signos de bronquiolitis constrictiva. Enfisema pulmonar moderado y signos de bronquiolitis respiratoria asociada al hábito tabáquico. Ateromatosis aortocoronaria y de vasos supraaórticos. Pequeñas adenopatías axilares bilaterales y pequeño nódulo mamario izquierdo, sin cambios. Esteatosis hepática difusa y hemangiomas hepáticos de similar tamaño. Adenopatías en el hilio hepático y ligamento gastrohepático, sin cambios. Colecistolitiasis.